Hallazgos:
Examen técnicamente adecuado, con buena opacificación de la arteria pulmonar y sus ramas. No se observan defectos de llene en el árbol arterial pulmonar compatibles con trombos. Tronco de la arteria pulmonar de 22 mm de diámetro. Cámaras cardiacas de tamaño conservado, con relación VD/VI < 1. Aorta de calibre normal, con ateromatosis parcialmente calcificada predominante en el arco aórtico y aorta descendente. Como variante anatómica se observa arteria vertebral izquierda naciendo directamente el arco aórtico. Pequeño nódulo de mediastino anterior de 6 mm, en posición paraaórtica. Adenopatía paratraqueal inferior derecha de 10 mm. Superficies pleurales y pericardio sin alteraciones. Árbol traqueo-bronquial principal permeable. Pulmones adecuadamente insuflados, sin imágenes de condensación ni nódulos mayores de 4 mm. Discreta bandas atelectásicas bibasales. Algunos quistes pulmonares pequeños de hasta 8 mm bilaterales. Esqueleto torácico sin lesiones traumáticas ni infiltrativas evidentes. Cambio degenerativo de columna dorsal. Hernia hiatal con ascenso del fondo gástrico en posición intratorácica. Aumento de glándula tiroides con un nódulo hipodenso del lóbulo izquierdo que se proyecta hacia a mediastino anterior, que mide 20 mm.

Impresión:
Examen sin evidencias de tromboembolismo pulmonar. Discretas bandas atelectásicas bibasales. Adenopatía mediastínica y nódulo del mediastino anterior que puede corresponder a adenopatía, inespecíficos. Ateromatosis aórtica. Nódulo tiroideo izquierdo. Se sugiere estudio dirigido con ecografía. Hernia hiatal.